Hallazgos: Árbol traqueo-bronquial principal permeable. Tapones mucosos hacia los segmentos bronquiales subsegmentarios bibasales. Atelectasia parcial pasiva de los segmentos basales del lóbulo inferior izquierdo. Ascenso del hemidiafragma izquierdo. No se observan imágenes de condensación ni nódulos. Derrame pleural laminar derecho. No se observa derrame pericárdico. Corazón de tamaño normal. Grandes vasos mediastínicos de trayecto y calibre normales. Ateromatosis cálcica parcialmente calcificada aórtica y de los vasos supraaórticos. No se observan linfonodos mediastínicos aumentados de tamaño. Cambio degenerativos de la columna dorsolumbar.
Impresión: Derrame pleural laminar derecho. Ateromatosis cálcica aórtica y de los vasos supraaórticos.